TOMOGRAFÍA COMPUTADA DE TÓRAX
DESCRIPCIÓN DE HALLAZGOS: Árbol tráqueo-bronquial principal permeable, con secreciones en tráquea distal y ambos bronquios fuentes. Opacidades centrolobulillares de predominio en ambos lóbulos superiores, de mayor magnitud. Escaso enfisema centrolobulillar y paraseptal, sin cambios. Superficies pleurales y pericardio sin alteraciones. Corazón de tamaño normal. Grandes vasos mediastínicos de calibre normal. Arteria subclavia derecha aberrante, No se observan linfonodos mediastínicos aumentados de tamaño. Cambios degenerativos en columna dorsal.
IMPRESIÓN: Opacidades centrolobulillares difusas, de mayor magnitud respecto a examen previo, posiblemente bronquiolitis respiratoria asociada a tabaco. Nódulos pulmonares bilaterales, de naturaleza indeterminada. Escaso enfisema pulmonar, sin cambios.